Informe de TC de tórax

Hallazgos:
Árbol traqueo-bronquial principal permeable. Pequeña traqueocele superior derecho de 4 mm. Opacidades en vidrio esmerilado perihiliares bilaterales, en algunas áreas asociado a engrosamiento septal (patrón empedrado), predominantemente en los lóbulos superiores. Atelectasias subsegmentarias basales bilaterales, mayor a derecha. No se observa engrosamiento ni derrame pleural. Tampoco hay neumotórax. Corazón de tamaño normal. No se observa engrosamiento ni derrame pericárdico. Grandes vasos mediastínicos de trayecto y calibre conservados. Algunos linfonodos hiliares, prevasculares y paratraqueales, todos menores a 10 mm de diámetro menor. Esqueleto torácico sin evidencia lesión ósea traumática ni destructiva.

Impresión diagnóstica:
Los hallazgos descritos impresionan estar en el contexto de una neumonía por agente oportunista. Considerar como agente etiológico más probable pneumocystis jiroveci.